TC de tórax

Descripción de hallazgos:
Árbol traqueo-bronquial principal permeable. No se observan nódulos pulmonares sospechosos. En el lóbulo inferior derecho hay opacidades en vidrio esmerilado, de morfología plana y distribución periférica, aparentemente atelectásico o cicatricial. Leve enfisema de predominio paraseptal. Superficies pleurales lisas. No hay derrame pleural. Corazón de tamaño normal. Grandes vasos mediastínicos de trayecto y calibre normales. Ateromatosis aórtica calcificada. No se observan linfonodos mediastínicos aumentados de tamaño. Esqueleto torácico sin lesiones traumáticas ni infiltrativas evidentes.

Impresión:
Sin evidencias de diseminación torácica. Enfisema pulmonar leve. Ateromatosis aórtica calcificada.